TC DE TÓRAX

HALLAZGOS:
Arbol traqueo bronquial permeable. Parénquima pulmonar, sin imágenes de condensación. Minimo enfisema pulmonar aislado del LID. Persisten sin cambios nódulos pulmonares de 2 mm en la língula (imagen 101) y segmento superior de lóbulo inferior izquierdo (imagen 73), calcificados. Corazón de tamaño normal. No se observa derrame pericárdico. Grandes vasos mediastínicos de trayecto y calibre normales. No se observa linfonodos mediastínicos aumentados de tamaño. Esqueleto torácico sin evidencias de lesión ósea destructiva. Reservorio de quimioterapia subcutáneo anterior al pectoral mayor derecho, con extremo distal de catéter en aurícula derecha.

IMPRESIÓN DIAGNÓSTICA:
Pequeños nódulos pulmonares, de aspecto benigno, sin cambios respecto a examen previo.